INFORME DE TC DE TÓRAX

HALLAZGOS:
Árbol tráqueo bronquial principal permeable. No se observa foco de condensación. Nódulos calcificados en los segmentos apical del lóbulo superior derecho y en el basal lateral del lóbulo inferior izquierdo (imágenes 100 y 236), benignos, sin cambios. No se identifica nódulos pulmonares sospechosos. Superficies pleurales y pericardio sin alteraciones. Corazón de tamaño normal. Grandes vasos mediastínicos de calibre y trayecto normales. Ateromatosis cálcica aórtica. No se identifica linfonodos mediastínicos aumentados de tamaño. Linfonodo cervical inferior izquierdo, sin cambios significativos. Esqueleto torácico sin lesiones traumáticas ni infiltrativas evidentes.

IMPRESIÓN DIAGNÓSTICA:
Examen sin evidencias de diseminación intratorácica de primario conocido.